INFORME DE TC DE TÓRAX

HALLAZGOS:
Árbol traqueo-bronquial principal permeable. Leve engrosamiento bronquial difuso. Pulmones con opacidades parcheadas en vidrio esmerilado, bilaterales con de predominio periférico y en los lóbulos inferiores. Algunas de estas de morfología redondeada. Atelectasias lineales en los lóbulos inferiores. No se identifican nódulos pulmonares mayores de 5 mm de diámetro. No se identifica derrame pleural. Pericardio sin alteraciones. Corazón de tamaño normal. Grandes vasos mediastínicos de trayecto y calibre normales. Tronco arteria pulmonar de 25 mm de diámetro. Leve ateromatosis calcificada aórtica. Linfonodos mediastínicos prominentes Esqueleto torácico sin lesiones, traumáticas ni destructivas evidentes.

IMPRESIÓN:
Neumonía multifocal con hallazgos radiológicos altamente sugerentes de neumopatía por CoVID- 19 Leve ateromatosis aórtica calcificada .